TOMOGRAFÍA COMPUTADA DE TÓRAX
HALLAZGOS: Árbol tráqueo bronquial principal permeable. No se observa imágenes de condensación. Pequeño nódulo de 4 mm en segmento posterior de LSD (imagen 53). Superficie pleural y pericardio sin alteraciones. Corazón de tamaño normal. Vasos mediastínicos de calibre y trayecto conservado. Reservorio de quimioterapia en tejido subcutáneo sobre el pectoral mayor derecho con catéter cuyo extremo distal se encuentra en vena cava superior. No se observan linfonodos mediastínicos aumentados de tamaño. Rasgo de fractura antigua en 3er arco costal lateral izquierdo. Resto del esqueleto torácico sin lesiones traumáticas ni destructivas.
IMPRESIÓN DIAGNÓSTICA: Pequeño nódulo pulmonar derecho de naturaleza indeterminada.